TC DE TÓRAX
HALLAZGOS: Vía aérea principal permeable. Al igual que en examen previo, se observa pequeñas imágenes nodulares centrolobulillares en el lóbulo superior derecho y en el segmento anterior del lóbulo superior izquierdo, con impactaciones mucosas distales. No se observa imágenes de condensación ni nódulos de aspecto sospechoso. Tampoco hay elementos de enfermedad pulmonar intersticial. Algunos nódulos calcificados bilaterales, benignos. No se observa derrame pleural. Engrosamiento pleuropulmonar apical bilateral, mayor a derecha, inespecífico y sin variaciones. Corazón de tamaño normal. Escasa cantidad de líquido pericárdico. Leve dilatación de la aorta ascendente de hasta 40 mm, sin cambios. Los restantes grandes vasos mediastínicos muestra calibre conservado. Ateromatosis calcificada aórtica y de vasos supraaórticos. Dilatación esofágica difusa, leve, sin cambios. No se observan linfonodos mediastínicos aumentados de tamaño. Esqueleto torácico sin lesiones traumáticas ni infiltrativas evidentes.
IMPRESIÓN: Signos inflamatorios de la vía aérea periférica en lóbulos superiores. Leve dilatación esofágica difusa, posiblemente en contexto de su enfermedad de base. Ateromatosis calcificada aórtica y dilatación de aorta ascendente.